Hallazgos: Árbol tráqueo-bronquial principal permeable. Pulmones bien insuflados, sin imágenes de condensación. Nódulos de 6 y 5 mm en segmentos medial y lateral del lóbulo medio. Nódulo de 5 mm en segmento basal anterior del lóbulo inferior derecho Nódulos de 4, 4 y 3 mm en segmento basal lateral del lóbulo inferior derecho Tres nódulos menores de 5 mm. En segmento basal posterior del lóbulo inferior izquierdo No se observa derrame pleural No se observa linfonodos mediastínicos aumentados de tamaño. Dilatación de segmento tubular de la Aorta ascendente, mide 46 mm. el tronco de la arteria pulmonar mide 31 mm. Diámetros aproximados (estudio no gatillado) de la raiz aortica (mm): Anillo:25 Senos: 50 Union sinotubular 36 No se demostró engrosamientos o abcesos perivalvulares. Los velos aorticos se ven engrosados y parcialmente calcificados. Corazón de tamaño normal. Sin derrame pericardico. Esqueleto toráxico sin alteraciones.
Impresión: Nódulos pulmonares bilaterales, de naturaleza indeterminada. Dilatación de la raiz aortica en la porcion sinusal, segmento tubular de aorta ascendente y tronco de la arteria pulmonar. Esclerosis valvular aortica.